Informe de TC de tórax

Antecedentes:
Masa cervical izquierda.

Descripción de hallazgos:
Vía aérea principal permeable. Engrosamiento difuso de paredes bronquiales. No se observa focos de condensación ni nódulos pulmonares de aspecto sospechoso. Moderado enfisema pulmonar paraseptal y centrolobulillar, con bulas apicales de hasta 6 cm a derecha. Placas pleurales calcificadas bilaterales, con compromiso bilateral de la pleura diafragmática. No se observa derrame pleural. Grandes vasos mediastínicos permeables y calibre conservado. Placas de ateroma parcialmente calcificadas parietales aórticas, algunas de superficie irregular en la aorta descendente abdominal. Corazón de tamaño aumentado, por dilatación de la región apical del VI. Calcificaciones en arterias coronarias. No se observa derrame pericárdico. Hernia hiatal por deslizamiento, con fondo gástrico ascendido al tórax. No se identifica adenopatías. Algunos linfonodos mediastínicos calcificados. No se observa lesiones óseas destructivas. Imagen focal hipodensa de 12 mm en el segmento hepático II, de aspecto quístico.

Impresión diagnóstica:
Moderado enfisema pulmonar. Signos de enfermedad pleural relacionada a asbesto. Ateromatosis aortocoronaria. Hernia hiatal. Dilatación apical ventricular izquierda.